TC de tórax

Descripción de hallazgos:
Vía aérea principal permeable. Ascenso de la cúpula frénica derecha. No se observa focos de condensación ni nódulos sospechosos. Bandas atelectásicas del lóbulo inferior derecho y lóbulo medio, sin cambios. No se observa derrame pleural. Corazón de tamaño normal. Algunas calcificaciones coronarias. No se observa derrame pericárdico. Grandes vasos mediastínicos de trayecto y calibre normal. Pequeñas calcificaciones parietales de la aorta. Reservorio de quimioterapia en plano subcutáneo de la región pectoral derecha, con extremo distal en unión cavo atrial. Adenopatía de la cadena mamaria interna derecha de 5 mm, previamente 3 mm. Han aparecido adenopatías paracardíacas derechas de hasta 6 mm Esqueleto torácico sin lesiones traumáticas ni destructivas. Calcificación mamaria derecha de 3 mm, sin cambios. Pequeña hernia hiatal por deslizamiento. Tiroides aumentada de tamaño, con nódulos bilaterales. Nódulo de 7 mm sólido en el tejido adiposo subcutáneo profundo de la región submamaria izquierda, inespecífico y sin cambios. Calcificación mamaria derecha. Pequeña imagen con densidad de tejido adiposo en músculos escapulares derechos, posiblemente lipoma.

Impresión diagnóstica:
Adenopatía de la cadena mamaria interna derecha de mayor tamaño que en estudio previo y aparición de pequeñas adenopatías paracardíacas derechas. Resto del estudio sin cambios significativos.